Informe de TC de tórax

Hallazgos:
No se observan defectos de llene en el territorio vascular pulmonar. El tronco de la arteria pulmonar principal mide 31 mm. La relación ventrículo derecho - ventrículo izquierdo es de menor de 1. Condensación en el lóbulo inferior izquierdo. Moderado derrame pleural izquierdo. Leve derrame pleural derecho y condensación subpleural basal derecha. Persisten las adenopatías mediastínicas e hiliares visibles en estudio anterior. Las adenopatías hiliares izquierdas disminuyen el calibre de rama arterial para segmento ápico posterior. Adenopatías intrapulmonares. Nódulo en el lóbulo superior izquierdo de 11 mm.

Impresión diagnóstica:
Examen negativo para tromboembolismo pulmonar. Moderado derrame pleural izquierdo y leve derecho. Condensación en ambos lóbulos inferiores mayor a izquierda. Adenopatías mediastínicas, hiliares e intrapulmonares izquierdas. Nódulo pulmonar izquierdo.